TC de tórax

Hallazgos:
Vía aérea principal permeable. Nódulos pulmonares peribroncovasculares rodeados de vidrio esmerilado en el segmento apical del lóbulo superior derecho, el mayor de 16 mm. Focos de relleno alveolar y vidrio esmerilado en el lóbulo medio, con una imagen nodular peribroncovascular cavitada de aproximadamente 26 mm. Otro pequeño nódulo periférico mal delimitado de 7 mm en la língula. No se observa derrame pleural. Superficie pleural lisa. Grandes vasos mediastínicos permeables y de calibre conservado. Corazón de tamaño normal. No se observa derrame pericárdico. Linfonodos axilares bilaterales aumentados de tamaño, con leve aumento de densidad tejido adiposo circundante. Linfonodos mediastínicos e hiliares menores de 10 mm. No se identifica lesiones óseas destructivas.

Impresión:
Vidrio esmerilado, nódulos pulmonares y condensaciones de predominio en lóbulo medio, de aspecto inflamatorio - infeccioso, en contexto de enfermedad de base, posiblemente por germen oportunista. Pequeñas adenopatías axilares bilaterales.